Tomografía computada de tórax
Hallazgos: Árbol tráqueo-bronquial principal permeable. Escasas bronquiectasias cilíndricas en ambos pulmones, con discreto aumento de grosor de sus paredes y algunas zonas aisladas de densidades centrolobulillares, sugerentes de impactación mucosa de la vía aérea pequeña. Grandes vasos mediastínicos de trayecto y calibre normal. Pulmones bien insuflados, sin imágenes de condensación ni nódulos. No se observa derrame pleural. No se observa linfonodos mediastínicos aumentados de tamaño. Corazón de tamaño normal.
Impresión diagnóstica: Bronquiectasias cilíndricas bilaterales.